Informe de TC de tórax
Hallazgos: Tráquea y bronquios principales permeables, de calibre normal. Pulmones bien insuflados, respecto a examen previo persisten focos peribronquiales de consolidación y áreas de vidrio esmerilado ubicadas en ambos lóbulos superiores y en el segmento posterior del lóbulo inferior izquierdo , la mayoría de menor tamaño, pero algunos focos en segmento superior del LID han aumentado, no hay lesiones cavitadas. Bandas atelectásicas bibasales. Nódulos pulmonares menores de 3 mm de diámetro de naturaleza indeterminada en ambos pulmones, estables. Leve derrame pleural derecho no encapsulado. Grandes vasos de trayecto normal. La aorta ascendente mide 3,3 cm y la descendente 2,8 cm con calcificaciones parietales. El tronco de la arteria pulmonar mide 29 mm. Corazón de tamaño normal. Pericardio sin alteraciones. No se observan linfonodos mediastínicos aumentados de tamaño. Linfonodos calcificados hiliares derechos. A nivel de T8 persiste masa para vertebral derecha de 1,4 x 4,11 x 3,8 cm.
Impresión: Control de neutropenia febril, ha disminuido la mayoría de las opacidades pulmonares, si bien un par de focos en LID han aumentado. Atelectasias basales bilaterales. Masa paravertebral derecha. Ateromatosis aórtica.